Informe de TC de tórax
Descripción de hallazgos: Tráquea y bronquios principales permeables. Estructuras vasculares mediastínicas de trayecto y calibre normales. Corazón de tamaño normal. Pericardio fino. No se observa linfonodos mediastínicos aumentados de tamaño. Enfisema centro lobulillar y paraseptal de distribución heterogénea (predominio en lóbulos superiores), de moderada cuantía, sin cambios con respecto a examen previo Nódulo sólido de contorno irregular en el segmento apical de lóbulo superior derecho de 6 mm de diámetro (113 mm3 ) (imagen 75), sin cambios. Nódulo sólido 3 mm diámetro en segmento superior del lóbulo inferior izquierdo (imagen 129), sin cambios.
Impresión: Enfisema centrolobuillar y paraseptal sin cambios. Pequeños nódulos pulmonares de naturaleza indeterminada, estables en tamaño.